TC de tórax
Descripción de hallazgos: Se logra adecuada opacificación de la arteria pulmonar y sus ramas, no evidenciándose defectos de llenado hasta las ramas subsegmentarias visibles, ni imágenes luminales sugerentes de trombo. Arteria pulmonar mide 23 mm a nivel del tronco. Grandes vasos mediastínicos de trayecto y calibre normal. Calcificaciones parietales de la aorta torácica. Corazón de tamaño normal con relación VD/VI menor de 1. No se observa derrame pericárdico. Árbol tráqueo-bronquial principal permeable. Pulmones bien insuflados, sin sombras de condensación ni nódulos. Algunas imágenes quísticas aisladas en los lóbulos superiores y tenues de enfisema centrolobulillar. Como variante de la normalidad de se identifica cisura accesoria en el lóbulo superior derecho. Bandas atelectásicas bibasales. No se observa derrame pleural. No se observa linfonodos mediastínicos aumentados de tamaño.
Impresión diagnóstica: Examen negativo para TEP. Leve enfisema pulmonar. Ateromatosis cálcica de la aorta torácica.